Tomografía computada de tórax
Hallazgos: Árbol traqueo bronquial principal permeable. Traqueoceles. Engrosamiento de la pared traqueal, bronquios principales y segmentarios. Pulmones sin imágenes de condensación. No se observan nódulos pulmonares de aspecto sospechoso. Áreas de atrapamiento aéreo en lóbulo inferior derecho. Enfisema paraseptal leve No se observa derrame pleural Superficies pleurales y pericardio sin lesiones Corazón de tamaño normal. Grandes vasos mediastínicos son de trayecto y calibre normal. Adenopatías hiliares bilaterales de hasta 10 mm inespecíficas. No se observan lesiones infiltrativas en esqueleto torácico
Impresión diagnóstica: Adenopatías hiliares, inespecíficas. Alteración de la vía aérea de patrón obliterativo.